Descripción de hallazgos:
Vía aérea principal permeable. Múltiples focos de condensación y vidrio esmerilado parcheados en todo los lóbulos pulmonares de predominio periférico y en lóbulos inferiores. No se identifican nódulos sospechosos. Sin derrame pleural ni neumotórax. Corazón de tamaño normal, no se identifica derrame pericárdico. Grandes vasos mediastínicos de que este calibre normal. No se identifican adenopatías mediastínicas. No se identifican lesiones óseas de aspecto agresivo. Elemento metálico la cabeza humeral derecha. Contenido denso en la vesícula, sugerentes de litiasis.

Impresión:
Neumonía multifocal con patrón altamente sugerente de COVID-19.